TC de tórax

Descripción de hallazgos:
Árbol traqueo-bronquial principal permeable. Finas bandas atelectasicas subsegmentarias en el LM y segmento lingular inferior. Nódulo solido de 3 mm en el lóbulo inferior izquierdo (imagen 107). Superficies pleurales y pericardio sin alteraciones. Corazón de tamaño normal. Grandes vasos mediastínicos de trayecto y calibre normales. No se observan linfonodos mediastínicos aumentados de tamaño. Esqueleto torácico sin lesiones traumáticas ni infiltrativas evidentes. Catéter de QMT con su extremo distal en aurícula derecha.

Impresión:
Pequeño nódulo pulmonar de naturaleza indeterminada.